Tomografía computada de tórax
Antecedentes: Sospecha de neoplasia de colon.
Hallazgos: Vía aérea principal permeable. Algunas bronquiectasias cilíndricas en las bases pulmonares. No se observa focos de condensación ni nódulos pulmonares. Pequeños nódulos calcificados pulmonares derechos, benignos. Leve engrosamiento septal y tenues opacidades reticulares bibasales periféricas, no se observa panalización. No se identifica derrame pleural. Grandes vasos mediastínicos permeables y de calibre normal. Placas de ateroma parcialmente calcificadas parietales aórticas y en los troncos supraaórticos. Corazón de tamaño normal. Calcificaciones en arterias coronarias y en el plano valvular aórtico. No se observa derrame pericárdico. No se identifica adenopatías. Pequeños nódulos hipodensos tiroideos bilaterales. Esqueleto torácico sin lesiones infiltrativas. Leve disminución de altura de aspecto degenerativo de cuerpos vertebrales dorsales medios.
Impresión: Signos de enfermedad pulmonar intersticial inicial. Bronquiectasias bibasales. Ateromatosis aortocoronaria.